Informe de TC de tórax
Hallazgos: Vía aérea principal permeable. Lesión endobronquial irregular de densidad cálcica en la bifurcación del bronquio principal izquierdo, parcialmente oclusiva, determina engrosamiento focal de la pared bronquial a este nivel. La pared del bronquio para el lóbulo superior izquierdo es algo regular y los bronquios de la língula están ocluidos por contenido hipodenso. No se observan focos de condensación ni nódulos sospechosos. Enfisema centrolobulillar leve y paraseptal sustancial. Superficies pleurales y pericardio sin alteraciones. Grandes vasos mediastínicos de calibre conservado. Ateromatosis aórtica y coronaria. Corazón de tamaño normal. No se observa linfonodos mediastínicos aumentados de tamaño. Fracturas consolidadas del cuerpo del esternón, del tercer y cuarto arcos costales anterior izquierdos y tercer, cuarto y quinto derechos. Espondilosis dorsal. No se observa lesiones óseas destructivas en el esqueleto torácico. Pequeña hernia hiatal por deslizamiento. Pequeño nódulo subcutáneo superficial de 9 mm en la región pectoral izquierda, inespecífico.
Impresión: Lesión endoluminal calcificada en el bronquio principal izquierdo, parcialmente obstructiva, puede corresponder a cuerpo extraño. Enfisema pulmonar. Ateromatosis aortocoronaria. Hernia hiatal.